Tomografía computada de tórax

Hallazgos:
Árbol traqueo-bronquial principal permeable. No se observa imágenes de condensación. Algunos pequeños nódulos pulmonares sólidos de entre 3 y 6 mm, el de mayor tamaño ubicado en el segmento basal lateral del lóbulo inferior derecho (imágenes 187, 158, 235). Atelectasia lineal en la língula y base del lóbulo inferior derecho. Superficies pleurales y pericardio sin alteraciones. Corazón de tamaño normal. Calcificaciones coronarias. Grandes vasos mediastínicos de trayecto y calibre normales. Ateromatosis en el arco aórtico. No se observa linfonodos mediastínicos aumentados de tamaño. Esqueleto torácico sin lesiones traumáticas ni infiltrativas evidentes.

Impresión:
Pequeños nódulos pulmonares, de etiología indeterminada. Ateromatosis aortocoronaria.